INFORME DE TC DE TÓRAX

HALLAZGOS:
Tráquea y bronquios principales permeables. Múltiples nódulos pulmonares bilaterales de distribución al azar, con algunos pericisurales. A modo de ejemplo los mayores miden hasta 6 mm a derecha en LM (imagen 174) y 8 mm a izquierda en LII (Imagen de 211). No se identifican áreas de condensación. Atelectasias lineales en el aspecto posterior de ambos campos pulmonares. Quiste aéreo de pared fina de 7 mm en lóbulo superior derecho. No se observa derrame pleural ni pericárdico. Corazón de tamaño normal. Grandes vasos mediastínicos permeables y de calibre normal. Aorta con placas parietales parcialmente calcificadas. Tronco vasculares supraaórticos de calibre normales, con leve ateromatosis. Se observan múltiples adenopatías axilares y retropectorales bilaterales de hasta12 mm y retrocrurales de hasta 17 mm. Nódulos de hasta 14 mm en el espesor del tejido celular subcutáneo en la pared torácica anterior derecha y en la región dorsal izquierda (imagen 191 y 163 respectivamente).Pequeñas adenopatías paracardíacas bilaterales de 8 mm, periesofágicas de 8 mm e hiliares de hasta10mm. En mediastino no se observan otros linfonodos mayores de 10 mm. Esqueleto torácico sin lesiones óseas destructivas evidentes. Desviación dextroconvexa la columna dorsal

IMPRESIÓN:
Control linfoma en etapificación. Múltiples nódulos pulmonares bilaterales posiblemente secundarios. Lesiones nodulares en pared del tórax y múltiples adenopatías axilares, retropectorales, mediastínicas, retrocrurales en contexto de compromiso secundario por su enfermedad de base. Ateromatosis aórtica y de vasos supraaórticos.